Descripción de hallazgos: Tubo endotraqueal en posición adecuada. Extenso foco de condensación en el lóbulo inferior derecho, con área de vidrio esmerilado en el segmento basal anterior. El lóbulo inferior izquierdo también se observa condensado en su segmento basal posterior y lateral. El segmento basal ántero-medial presenta vidrio esmerilado. Persisten sin cambios significativos varios focos parcheados de atenuación en vidrio esmerilado en los lóbulos superiores. Se ha agregado un componente de condensación y vidrio esmerilado en el lóbulo medio. Derrame pleural de escasa cuantía a izquierda. No se observa derrame pleural a derecha. Drenaje pleural derecho instalado en el plano de la cisura. Su extremo distal se observa en el tercio superior. Cámaras cardiacas sin cambios. No se observa derrame pericárdico. Líneas venosas en vena cava superior.